TOMOGRAFÍA COMPUTADA DE TÓRAX
HALLAZGOS: Adecuado contraste de la arteria pulmonar y sus ramas principales. Defecto de llene central en rama para el segmento basal posterior del lóbulo inferior derecho compatible con trombo. Tronco de la arteria pulmonar de calibre conservado, mide 24 mm. Corazón de tamaño normal, con adecuada relación entre sus cámaras. No se observa derrame pericárdico. Aorta torácica de calibre normal, permeable. No se observa adenopatías mediastínicas. Sonda enteral con extremo distal con un loop y extremo distal en el tercio medio del esófago. Derrame pleural leve a derecha y moderado a izquierda, de similar cuantía. Catéter yugular derecho con extremo distal en vena cava superior. Vía aérea principal permeable. Tubo traqueal en posición baja, con extremo distal a 10 mm de la carina. Disminución de volumen del pulmón izquierdo, con engrosamiento septal y bandas pleuroparenquimatosas, cambios de aspecto crónico. También hay algunos de estos cambios, aunque en menor cuantía, en el lóbulo superior derecho. Quistes aéreos en el lóbulo inferior izquierdo de hasta 25 mm, sin cambios. Persisten extensos focos de condensación del lóbulo inferior derecho y el compromiso nodular centrolobulillar derecho de predominio periférico, de similar extensión. Neumotórax laminar derecho y neumomediastino, en disminución. Esqueleto torácico sin lesiones infiltrativas. Deformidad de la caja torácica, con marcada incurvación escoliótica de la columna dorsolumbar de convexidad izquierda. Filtro en vena cava inferior.
IMPRESIÓN: Tromboembolismo pulmonar segmentario del lóbulo inferior derecho, sin signos de sobrecarga ventricular derecha. Tubo traqueal en posición baja. Sonda enteral mal posicionada. Leve disminución del neumotórax y del neumomediastino. Resto sin cambios significativos.